Informe de TC de tórax

Descripción de hallazgos:
Derrame pleural derecho laminar (ha disminuido en comparación con examen de agosto 2014). Aumento de grosor difuso de las hojas pleurales a derecha. Significativa disminución de la expansión del pulmón derecho en relación a tomografías computadas previas, apreciándose mayor retracción de las estructuras broncovasculares en las atelectasias redondas del lóbulo medio e inferior. Han aparecido además numerosas bandas atelectásicas subsegmentarias en este pulmón. Traquea y bronquios principales permeables. Escaso enfisema en lóbulos superiores. No se observa adenopatías mediastínicas Corazón de tamaño normal. Aorta y arteria pulmonar de calibre normales. Abundantes placas calcificadas en las paredes aórticas.

Impresión:
Enfermedad pleural difusa a derecha, con derrame laminar. Atelectasias redondas en lóbulo medio e inferior derecho, con significativa disminución de la expansión de este pulmón.